Informe de TC de tórax
Descripción de hallazgos: Examen técnicamente adecuado, con buena opacificación de la arteria pulmonar y sus ramas. No se observan defectos de llene en el árbol arterial pulmonar compatibles con trombos. Vía aérea principal permeable, con tubo traqueal a 25 mm de la carina. Aumento del compromiso pulmonar, con mayor extensión de los focos de condensación y vidrio esmerilado, particularmente en los lóbulos superiores. Aparición de mínimo derrame pleural izquierdo. Tubo de drenaje pleural ingresando por el aspecto anterolateral derecho de la pared torácica y su extremo distal en el tercio superior del hemitórax ipsilateral. Corazón de tamaño normal, sin derrame pericárdico. Grandes vasos mediastínicos de calibre normal. Ateromatosis aórtica. Adenopatías hiliares bilaterales de 10 mm. Esqueleto torácico sin lesiones traumáticas ni destructivas. Catéteres venosos centrales bilaterales (2), con sus extremos distales en vena cava superior. Lesión de estirpe lipomatosoa en el músculo subescapular izquierdo, sin cambios.
Impresión: Examen sin evidencia de tromboembolismo pulmonar. Mayor extensión de la neumonía multifocal. Aparición de mínimo derrame pleural izquierdo. Adenopatías hiliares bilaterales. Resto del estudio sin cambios significativos.